Informe de TC de tórax
Hallazgos: Examen limitado por artefacto de movimiento respiratorio. Árbol traqueo-bronquial principal permeable. Pulmones sin imágenes de condensación. Nódulo de 4mm en segmento apical de lóbulo superior derecho (imagen 113, serie 2). Dos nódulos calcificados en de lóbulo superior izquierdo, benignos. No se observa nódulos de carácter sospechoso. Superficies pleurales y pericardio sin alteraciones. Corazón de tamaño normal. Extensas calcificaciones en arterias coronarias. Marcapaso en pared torácica anterior izquierda con extremo distal de electrodos en orejuela derecha y tercio apical del VD. Grandes vasos mediastínicos de trayecto y calibre normales. Calcificaciones parietales en aorta y troncos supraaoticos. No se observan linfonodos mediastínicos aumentados de tamaño. Esqueleto torácico sin lesiones. Ginecomastia bilateral.
Impresión: Ateromatosis aortocoronaria.